TC de tórax
Descripción de hallazgos: Extensa placa pleural calcificada en la pared antero lateral del hemitórax derecho. También se observa una placa pleural calcificada en relación a la cúpula diafragmática derecha. Bandas parenquimatosas densas en el lóbulo medio en relación a la placa pleural antes descrita. Algunas de estas bandas tienden a incurvarse hacia la periferia. En este lóbulo se observa también un nódulo de 6.5 mm de diámetro. Se observa bronquios de paredes discretamente engrosadas en ambos lóbulos inferiores, língula y lóbulo medio, con discreta dilatación cilíndrica e impactación mucosa de algunos de ellos. No se observa focos de condensación. El árbol tráqueo bronquial principal se observa permeable. Se observa drenaje venoso anómalo de la vena del lóbulo superior izquierdo que desemboca en el tronco venoso braquio cefálico izquierdo. Cámaras cardiacas de tamaño normal salvo discreta prominencia del tracto de salida del ventrículo derecho. No se observa derrame pericárdico. No se observa derrame pleural.
Impresión: Las calcificaciones pleurales posiblemente corresponden a manifestación de enfermedad pleural relacionada al asbesto. Nódulo pulmonar de naturaleza indeterminada en el lóbulo medio. Drenaje venoso anómalo del lóbulo superior izquierdo. La dilatación cilíndrica de algunas estructuras bronquiales, con aumento de grosor de sus paredes e impactación mucosa son alteraciones que pueden presentarse en pacientes con asma.